Tomografía computada de tórax

Hallazgos:
Adecuada opacificación de la arteria pulmonar y de ramas principales. No se identifica defectos de llenado sugerentes de trombo. El calibre de la arteria pulmonar es de 24 mm. La relación ventrículo derecho - ventrículo izquierdo es menor a 1. No se observan linfonodos mediastínicos mayores de 10 mm de diámetro. Aorta permeable de calibre habitual. Corazón de tamaño normal. No se observa derrame pericárdico. En ambos campos pulmonares se identifica aumento del intersticio periférico, con presencia retículo intralobulillar que se hace más manifiesto hacia las bases, en donde constituye algunas imágenes compatibles con panalización asociados a bronquiectasias y bronquiolectasias por tracción. Vidrio esmerilado difuso más evidente en los lóbulos superiores. Al comparar con examen previo el compromiso intersticial ha progresado comprometiendo también áreas que se apreciaban sanas y evolucionando hacia la panalización en otras previamente comprometidas. No se observa derrame pleural.

Impresión:
Examen negativo para TEP. Enfermedad pulmonar difusa, con signos de progresión rápida de su compromiso.